TC de tórax
Descripción de hallazgos: Árbol traqueo-bronquial principal permeable. Parénquima pulmonar sin imágenes de condensación ni nódulos mayores de 4 mm. Corazón de tamaño normal. No se observa derrame pericárdico. Grandes vasos mediastínicos de trayecto y calibre normales. Ateromatosis de la aorta y troncos supraaórticos. No se observan linfonodos mediastínicos aumentados de tamaño. Hernia hiatal por deslizamiento ascenso del fondo gástrico al tórax. No se observa derrame pleural. Esqueleto torácico sin lesiones óseas destructivas.
Impresión diagnóstica: Examen sin evidencias de diseminación intratorácica de primario conocido. Hernia hiatal por deslizamiento. Ateromatosis aórtica y de los troncos supraaórticos.